Tomografía computada de tórax
Hallazgos: Árbol traqueo- bronquial principal permeable. No se observa focos de condensación ni nódulos sospechosos. Atelectasia basal subsegmentaria izquierda. Superficies pleurales y placa de sin alteraciones. Corazón de tamaño normal. Grandes vasos mediastínicos de trayecto y calibre normales. No se observan linfonodos mediastínicos aumentados de tamaño. Esqueleto torácico sin lesiones traumáticas ni destructivas.
Impresión: Atelectasia basal subsegmentaria izquierda.